Tomografía computada de tórax
Antecedentes: Fibromatosis pseudosarcomatosa. Se cuenta con examen de 2016 para comparar. Hemos. Vía aérea principal permeable. Cambios secuelares de aspecto actínico en el lóbulo superior derecho. No se observa focos de condensación ni nódulos de carácter sospechoso. Han aparecido algunas opacidades subpleurales en vidrio esmerilado en el lóbulo inferior izquierdo y el segmento apicoposterior de lóbulo superior izquierdo. No se observa derrame pleural ni nódulos pleurales. Grandes vasos del mediastino permeables. Algunas placas de ateroma parcialmente calcificadas aórticas. Engrosamiento parietal leve de la arteria subclavia derecha. No se observa adenopatías. Corazón de tamaño normal, no se observa derrame pericárdico. Esqueleto torácico sin lesiones traumáticas o destructivas. Hernia hiatal por deslizamiento.
Impresión: Opacidades en vidrio esmerilado pulmonares izquierdas, inespecíficas, pudieran ser de origen inflamatorio. Ateromatosis aórtica. Hernia hiatal.